Tomografía computada de tórax
Descripción de hallazgos: Árbol traqueo-bronquial principal permeable. Algunos pequeños focos de condensación peribroncovasculares en segmento posterior de lóbulo superior derecho y segmentos superior, basal posterior y basal lateral del lóbulo inferior derecho, algunos de aspecto nodular. Nódulos pulmonares de carácter indeterminado, el de mayor tamaño de 4 mm en el segmento posterior del lóbulo superior derecho (97/313). Moderado enfisema pulmonar de predominio centrolobulillar. No se observa derrame pleural ni pericárdico. Corazón de tamaño normal. Aorta con placas ateromatosas calcificadas. Arteria pulmonar de 22/mm. No se observan linfonodos mediastínicos aumentados de tamaño. Múltiples lesiones líticas en los cuerpos vertebrales tóraco-lumbares.
Impresión: Focos de condensación a derecha. Nódulos pulmonares de carácter indeterminado. Moderado enfisema pulmonar. Múltiples lesiones líticas en el esqueleto torácico.